Tomografía computada de tórax
Descripción de hallazgos: Árbol tráqueo bronquial principal permeable. Grandes vasos mediastínicos de calibre y trayecto normal. En la periferia de segmentos basales posteriores y laterales de ambos lóbulos inferiores se identifican opacidades en vidrio esmerilado y reticulares, algunas bronquiolectasias por tracción y leve engrosamiento bronquial focal segmentario y subsegmentario, asociados a finas bandas atelectásicas bibasales. No se identifican focos de condensación ni nódulos pulmonares sospechosos. No se observa derrame pleural. No se identifican adenopatías mediastínicas. Timo en el mediastino anterior aumentado de tamaño hasta 30 mm, de morfología normal, con algunas zonas de menor densidad, compatibles con reemplazo graso. Aumento de tamaño difuso del lóbulo tiroídeo derecho, No se observa lesiones óseas torácicas destructivas. Catéter de reservorio subcutáneo pectoral izquierdo con el extremo de su catéter en vena cava superior.
Impresión: Opacidades residuales pulmonares bibasales. Hiperplasia tímica.